Informe de TC de tórax
Descripción de hallazgos: Árbol tráqueo bronquial principal permeable. Pulmones bien insuflados con algunas bandas atelectásicas en base derecha. Fino retículo intralobulillar periférico bilateral asociado a escasas bronquiolectasias por tracción, sin panalización. No se observan focos de condensación ni nódulos mayores de 4 mm. Superficie pleural sin alteraciones Corazón de tamaño normal. Grandes vasos mediastínicos de trayecto y calibre normales. Ateromatosis cálcica aórtica, en arterias coronarias y en troncos supraaórticos a nivel proximal. No se observa linfonodos mediastínicos aumentados de tamaño. Esófago dilatado en toda su extensión, con contenido alimentario en su interio, asociado a engrosamiento concéntrico difuso de sus dos tercios distales de hasta 9 mm. Pequeña hernia hiatal por deslizamiento, con ascenso del fondo gástrico al tórax. Signos de espondilosis dorsal multisegmentaria. Acuñamiento vertebral de plataforma superior de L1 y leve disminución de altura anterior de cuerpos vertebrales dorsales medios.. Granulomas hepaticos.
Impresión: Dilatación esofágica sugerente de acalasia. Engrosamiento parietal de esófago medio y distal, que puede ser de origen inflamatorio o neoplásico. Hernia hiatal por deslizamiento. Signos de enfermedad pulmonar intersticial difusa con incipientes elementos de fibrosis. Ateromatosis cálcica aorto-coronaria y de emergencia de los troncos supraárticos. Acuñamiento de L1.